Tomografía computada de tórax

Descripción de hallazgos:
Árbol traqueo-bronquial principal permeable. Pulmones adecuadamente insuflados, sin imágenes de condensación. Nódulo de 4mm en segmento basal posterior derecho (imagen 173) Nódulo de 5mm en la periferia del segmento basal lateral izquierdo. (Imagen 196) Nódulo de 9mm en segmento basal anterior derecho (imagen 229) En examen previo existía relleno alveolar de lóbulos inferiores, el que se ha resuelto, lo que impide la comparación de los nódulos descritos respecto a dicho estudio. Superficies pleurales y pericardio sin alteraciones. Corazón de tamaño normal. Grandes vasos mediastínicos de trayecto y calibre normales. El tronco de la arteria pulmonar mide 28mm. No se observan linfonodos mediastínicos aumentados de tamaño. Esqueleto torácico sin lesiones de aspecto agresivo.

Impresión diagnóstica:
Nódulos pulmonares de naturaleza indeterminada. Resolución de focos de consolidación de lóbulos inferiores.